Informe de TC de tórax

Descripción de hallazgos:
Examen limitado por artefacto de movimiento e hipoinsuflación. Se identifican defectos de llene central en ramas de la arteria pulmonar, que comprometen la arteria interlobar, con extensión hacia los segmentos basales lateral, posterior y medial y hacia el segmento superior del lóbulo inferior derecho. Defecto de llene lineal en el segmento distal de la arteria pulmonar izquierda, con extensión hacia el segmento anterior del lóbulo superior izquierdo, segmentos lingulares y segmento basal posterior del lóbulo inferior izquierdo. Tronco de la arteria pulmonar de 26 mm de diametro. Corazón aumentado de tamaño, con relación VD/VI menor a 1. No se identifican trombos intracavitarios. Restante grandes mediastínicos de calibre conservados.. Elongación de vasos supraaórticos. Placas ateromatosas con escasas calcificaciones en aorta. Árbol traqueo-bronquial principal permeable. No se observa imágenes de condensación ni nódulos mayores de 5 mm.. Vidrio esmerilado difuso, posiblemente por hipoinsuflación. Pericardio sin alteraciones. No se observa derrame pleural. No se identifican linfonodos mediastínicos aumentados de tamaño. Algunos linfonodos hiliares izquierdos calcificados. Esqueleto óseo sin lesiones infiltrativas evidentes.

Impresión diagnóstica:
Ttromboembolismo pulmonar de aspecto reciente con compromiso central y de ramas subsegmentarias bilaterales, sin signos de sobrecarga ventricular derecha.. Ateromatosis aórtica.